Descripción de hallazgos:
Artefacto por movimiento respiratorio. Vía aérea principal permeable. Derrame pleural moderado bilateral, no loculado, con densidad de agua. Atelectasia parcial de los lóbulos inferiores. Áreas de relleno alveolar en el segmento superior del lóbulo inferior derecho, adyacente a atelectasia. Algunas opacidades reticulares y vidrio esmerilado periféricas en el lóbulo superior izquierdo y lóbulo medio, con leve respeto subpleural y con algunos micronódulos calcificados. Glándula tiroides aumentada de tamaño, con nódulos bilaterales, algunos calcificados, a derecha se extienden al mediastino superior. Aumento de calibre del tronco de la arteria pulmonar, mide 36 mm. Placas de ateroma calcificadas parietales aórticas y en troncos supraaórticos. Corazón de tamaño normal. Calcificaciones en arterias coronarias. No se observa lesiones óseas destructivas. Cambios degenerativos glenohumerales, con calcificaciones de partes blandas adyacentes, mayores a derecha.Secuelas de fracturas costales posteriores izquierdas.

Impresión:
Derrame pleural bilateral. Dilatación de la arteria pulmonar. Foco de relleno alveolar del lóbulo inferior derecho. Bocio nodular endotorácico. Ateromatosis aortocoronaria. Algunos cambios fibróticos pulmonares bilaterales, inespecíficos.